Informe de TC de tórax

Hallazgos:
Examen técnicamente adecuado, con buena opacificación de la arteria pulmonar y sus ramas. No se observan defectos de llene en el árbol arterial pulmonar compatibles con trombos. Tronco de la arteria pulmonar de 27 mm de diámetro. Corazón aumentado de tamaño, a expensas de las aurículas, con relación VD/VI menor a 1. Leve a moderado derrame pericárdico. Tenues calcificaciones en el anillo valvular mitral. Grandes vasos mediastínicos de trayecto normal, Aorta ascendente mide 41 mm en el eje axial, Ateromatosis cálcica en arco aórtico No se observa linfonodos mediastínicos ni hiliares aumentados de tamaño. Árbol traqueo-bronquial principal permeable. No se observan focos de condensación. Patrón intersticial bilateral, caracterizado por opacidades reticulares, algunas bronquiectasias y bronquiolectasias por tracción, de distribución periférica y predominio basal, especialmente en el lóbulo inferior izquierdo, sin panalización. También se observa leve engrosamiento septal y algunas opacidades en vidrio esmerilado de distribución en parche. Opacidad periférica en vidrio esmerilado de bordes mal definidos, con algunas bronquiolectasias en su interior, en el segmento anterior del LSI (imagen 92). No se observan nódulos mayores a 4 mm. No se observa derrame pleural ni neumotórax. Algunos signos degenerativos en en columna dorsal. Calcificaciones en las partes blandas perihumerales bilaterales.

Impresión:
Examen sin evidencias de tromboembolismo pulmonar. Enfermedad intersticial pulmonar con elementos de fibrosis, con patrón de posible UIP. Algunos signos de edema intersticial pulmonar sobreagregado. Opacidad pulmonar focal en el lóbulo superior izquierdo de naturaleza indeterminada. Se sugiere controlar en 3 meses. Cardiomegalia y leve a moderado derrame pericárdico. Dilatación de la aorta ascendente. Ateromatosis aórtica.